Descripción de hallazgos: Árbol traqueo -bronquial principal permeable. No se identifica imágenes de condensación ni nódulos sospechosos. Pericardio sin alteraciones. No se observa derrame pleural. Grandes vasos mediastínicos de calibre y trayecto conservados. Corazón de tamaño normal. No se identifican linfonodos mediastínicos mayores 10 mm. Esqueleto torácico sin lesiones de aspecto destructivo ni infiltrativo evidentes.
Impresión: Examen sin hallazgos patológicos.